TC DE TÓRAX
HALLAZGOS: Tráquea y bronquios principales permeables y de calibre normal. Moderado enfisema pulmonar centrolobulillar y paraseptal, mayor en las regiones superiores de ambos pulmones. En el segmento apical del lóbulo superior derecho se observa un nódulo sólido, ovalado de 10 mm de diámetro, que presenta una prolongación hacia la superficie pleural. Esta lesión presenta contornos espiculados, y una densidad de 144 UH en los cortes sin uso de contraste endovenoso. Luego de la inyección de contraste no se observa captación significativa y la densidad no alcanza a más de 140 UH. Nodulo de 9 mm en el segmento anterior del lobulo superior izquierdo, adosado a la superficie pleural mediastínica. Opacidades lineales de aspecto atelectásico basal bilateral. Grandes vasos de configuración y calibre conservaos. Corazón de tamaño normal. No se observa linfonodos hiliares o mediastínicos aumentados de tamaño. Glándulas suprarrenales normales.
IMPRESIÓN DIAGNÓSTICA: Moderado enfisema pulmonar. Nódulo en el lóbulo superior derecho, de naturaleza indeterminada, que dado su densidad y comportamiento con el contraste endovenoso puede corresponder a una lesión residual. Nodulo de naturaleza indeterminada en el segmento anterior del lobulo superior izquierdo. Se sugiere controlar.